Tomografía computada de tórax

Hallazgos:
Aorta de configuración y calibre normal. La aorta ascendente mide 3,4 y la descendente 2,8 cm, medido a nivel de la bifurcación de la arteria pulmonar. Placas de ateroma calcificadas en la aorta y vasos supraaórticos. Calcificaciones de arterias coronarias. Corazón de tamaño normal. No se observa linfonodos mediastínicos aumentados de tamaño. Enfisema pulmonar centro-lobulillar mayor en las regiones superiores de ambos pulmones. En las regiones anteriores de ambos lóbulos superiores se observan pequeños focos de aumento de densidad en vidrio esmerilado y opacidades lineales intralobulillares con leve dilatación bronquial. En las regiones basales se visualizan algunas opacidades lineales periféricas, vidrio esmerilado y leve dilatación bronquial con aspecto de una leve enfermedad intersticial. No se visualizan nódulos pulmonares.

Impresión:
Ateromatosis aórtica y de arterias coronarias. Enfisema pulmonar. Signos de leve enfermedad pulmonar intersticial, sin características de UIP, probablemente relacionado a tabaquismo.